TC de tórax

Hallazgos:
Examen técnicamente adecuado, con buena opacificación de la arteria pulmonar y sus ramas. Defectos de llene compatibles con trombos en ramas para el segmento anterior, posterior y apical del LSD, lóbulo medio, ramas segmentarias y subsegmentarias del LID, ramas segmentarias del LSI, língula y basales del LII . Otros Estos defectos son de ubicación central y dilatan las respectivas arterias, de aspecto agudo. Tronco de la arteria pulmonar de 23 mm de diámetro. Cámaras cardíacas de tamaño normal, con relación VD/VI > 1. Gandes vasos del mediastino de calibre conservado. Vasos supra-aorticos elongados. Adenopatía subcarinal de 10 mm. Linfonodos hiliares derechos y paraesofágicos de hasta 10 mm. Árbol traqueo-bronquial principal permeable. Atelectasias subsegmentarias bilaterales. No se observa focos de condensación ni nódulos sospechosos. No se observa derrame pleural. Esqueleto torácico sin lesiones infiltrativas evidentes. Adenopatías del ligamento gastroespénico y gastrohepático.

Impresión:
Tomboembolismo pulmonar segmentario y subsegmentario bilateral, sin signos de sobrecarga ventricular. Atelectasias subsegmentarias bilaterales.